Descripción de hallazgos: Severa escoliosis toraco lumbar que altera la anatomía normal. Árbol tráqueo-bronquial principal permeable ,con algunas secreciones en su lumen. Pulmones hipo insuflados, se observan focos de condensación en segmento ápico posterior del LSI y en segmentos basales en forma bilateral, de predominio a derecha, sin imágenes hipovasculares en su interior. No se observan nódulos mayores de 4 mm. No se observa derrame pleural ni neumotórax. No se observa linfonodos mediastínicos aumentados de tamaño. Grandes vasos mediastínicos de trayecto y calibre normal. Origen bovino de la arteria carótida común izquierda. Corazón de tamaño normal. Pericardio sin alteraciones. Elementos de osteosíntesis en columna torácica sin alteraciones evidentes. No se observan lesiones óseas destructivas.
Impresión diagnóstica: Focos de condensación en lóbulo superior izquierdo y bibasales que pueden ser atelectásicos o inflamatoria-infecciosos. Severa escoliosis toraco lumbar, con elementos de osteosíntesis.